TC DE TÓRAX

HALLAZGOS:
Árbol traqueo-bronquial principal permeable. Pulmones sin imágenes de condensación. Como variante anatómica se observa lóbulo accesorio de la vena ácigos. Nódulo pulmonar mixto que mide 6 mm en el segmento basal posterior del lóbulo inferior izquierdo (imagen 232). Otro pequeño nódulo en vidrio esmerilado en el mismo segmento de 4 mm (imagen 221). Superficies pleurales y pericardio sin alteraciones. Corazón de tamaño normal. Grandes vasos mediastínicos de trayecto y calibre normales. Como variante anatómica la arteria vertebral izquierda tiene su origen en la aorta. No se observan linfonodos mediastínicos aumentados de tamaño. Esqueleto torácico sin lesiones traumáticas ni infiltrativas evidentes.

IMPRESIÓN:
Nódulos subsólidos pulmonares izquierdos.